Hallazgos: Arbol traqueo principal permeable. Se tiene adecuada opacificación de la arteria pulmonar y sus ramas. Tronco de la arteria pulmonar de calibre normal (2.3 cm). No se observan defectos endoluminales sugerentes de trombosis. Pulmones bien insuflados. Nódulo en vidrio esmerilado de 6 mm,.en el segmento anterior del lóbulo superior derecho. Nódulo de 6 mm en vidrio esmerilado el segmento apicoposterior del lóbulo superior izquierdo. Nódulo sólido de 4 mm de diámetro en el segmento apicoposterior del lóbulo superior izquierdo. No observo derrame pleural. Corazón de tamaño normal. No observo linfonodos mediastínicos mayores a 10 mm.
Impresión diagnóstica: Pequeños nódulos de naturaleza indeterminada en los segmentos pulmonares mencionados.